Informe de TC de tórax

Hallazgos:
Árbol traqueo-bronquial principal permeable. No se identifica imágenes de condensación. Nódulo subpleural de 3 mm, en segmento basal lateral del lóbulo inferior izquierdo, sin cambios comparación estudio previo (imagen 115).Tres nódulos de 4 mm en el mismo segmento (im 192 y 214), también sin cambios. Superficies pleurales y pericardio sin alteraciones. Corazón de tamaño normal. Grandes vasos mediastínicos de calibre y trayecto normales. Ateromatosis de la raíz de la aorta, del arco aórtico, la aorta descendente y de los troncos supraaórticos. No se identifica linfonodos mediastínicos aumentado de tamaño. Esqueleto torácico sin lesiones óseas traumáticas ni destructivas. Espondilosis dorsal multisegmentaria. Gran hernia hiatal paraesofágica con ascenso del cuerpo gástrico, región antropilórica y unión gastroduodenal, con signos de vólvulo mesentero-axial, ya presente en estudio previo.

Impresión:
Nódulos pulmonares del lóbulo inferior izquierdo, de naturaleza indeterminada, sin cambios. Ateromatosis aórtica. Hernia hiatal paraesofágica, con volvulación mesenteroaxial..